Informe de TC de tórax
Hallazgos: Árbol tráqueo-bronquial principal permeable. No se observa focos de condensación. Pequeño nódulo cisural derecho con aspecto de linfonodo. Dos nódulos en vidrio esmerilado puro adyacentes en el lóbulo inferior izquierdo de 5 mm cada uno (imagen 227). No se observa derrame pleural. Pericardio sin alteraciones. Corazón de tamaño normal. Ateromatosis cálcica de arterias coronarias. Dilatación del tronco de la arteria pulmonar, mide 33 mm. Aorta torácica de trayecto y calibre normal, presenta algunas calcificaciones parietales. No se observa linfonodos mediastínicos aumentados de tamaño. Cambios postquirúrgicos en esófago distal. Esqueleto torácico sin lesiones destructivas ni infiltrativas evidentes.
Impresión: Nódulos en vidrio esmerilado inespecíficos en lóbulo inferior izquierdo, podría ser de naturaleza inflamatoria, se sugiere controlar con tomografía computada. Dilatación del tronco de la arteria pulmonar que puede estar en contexto de hipertensión pulmonar. Ateromatosis cálcica aorto coronaria.